Tomografía computada de tórax

Hallazgos:
Árbol traqueo-bronquial principal permeable. Pulmones bien insuflados, sin imágenes de condensación ni nódulos. Pequeña bula apical de 11 mm en el LSD. No se observa derrame pleural. Grandes vasos mediastínicos de trayecto y calibre normales. Reservorio de quimioterapia en región pectoral izquierda, con catéter subclavio izquierdo con su extremo en aurícula derecha. Corazón de tamaño normal. Pericardio sin alteraciones. No se observan linfonodos mediastínicos aumentados de tamaño. Esqueleto torácico sin lesiones.

Impresión:
Examen sin evidencias de diseminación neoplásica intratorácica.